TC de tórax
Descripción de hallazgos: Examen técnicamente adecuado, con buena opacificación de la arteria pulmonar y sus ramas. No se observan defectos de llene en el árbol arterial pulmonar compatibles con trombos. Tronco de la arteria pulmonar de 27 mm de diámetro. Cámaras cardiacas de tamaño conservado, con relación VD/VI < 1. Grandes vasos mediastínicos sin alteraciones. No se observan linfonodos mediastínicos mayores de 10 mm. Superficies pleurales y pericardio sin alteraciones. Árbol traqueo-bronquial principal permeable. Extensas opacidades de condensación de distribución periférica y de predominio en lóbulos inferiores. Aumento de los focos en vidrio esmerilado en los lóbulos superiores y medio con áreas de relleno alveolar, de similar distribución. Esqueleto torácico sin lesiones. Cambios degenerativos cervico-dorsales. Catéter venoso central izquierdo con extremo distal en la vena cava superior.
Impresión: Examen sin evidencias de tromboembolismo pulmonar. Aparición de múltiples focos de condensación y aumento de las áreas en vidrio esmerilado secundario a su patología inflamatorio-infecciosa conocida.